INFORME DE TC DE TÓRAX

HALLAZGOS:
Árbol traqueo-bronquial principal permeable. No se observa imágenes de condensación. Opacidad basal derecha de aspecto atelectásico. Nódulo de 4 mm en segmento basal posterior del lóbulo inferior derecho (imagen 182), no visible el estudio previo. Nódulo sólido de 5 mm en segmento basal lateral del lóbulo inferior izquierdo (imagen 229), sin cambios. Nódulo de 2 mm en segmento superior del lóbulo inferior izquierdo (imagen 154). Nódulo sólido de 4 mm en segmento superior del lóbulo inferior derecho (imagen 154), sin cambios. Corazón de tamaño normal. No se observa derrame pericárdico. Grandes vasos mediastínicos de calibre y trayecto normal. No se observa linfonodos mediastínicos aumentados de tamaño. Lesiones escleróticas vertebrales y costales, algunas con reacción perióstica de tipo agresivo, mayor que en examen previo. Reservorio de quimioterapia en región pectoral derecha con extremo distal en vena cava superior.

IMPRESIÓN:
Pequeños nódulos pulmonares bilaterales de naturaleza indeterminada, uno en el lóbulo inferior derecho no visible en examen previo. Lesiones escleróticas óseas compatibles con metástasis.